Hallazgos:
Adenopatías mediastínicas subcarinal de 27 mm, paraesofágica de 21 mm e hiliares derecha de 16 y 30 mm. Adenopatias hiliares izquierdas de 16 mm. Traquea y vía aérea principal permeable. No se observan focos de condensación. Nódulos pulmonares de 16 y 19 mm en el segmento basal anterior del lóbulo inferior derecho. Ha aparecido un nódulo de 6 mm en el segmento apico posterior del lóbulo superior izquierdo. Persisten los nódulos de 5 y 6 mm descritos en la língula en el examen previo, sin variaciones, y ha aparecido uno de 9 mm. Han aparecido en el segmento superior del lóbulo inferior derecho 3 nodulos, uno en vidrio esmerilado de 13 mm, uno satélite a este último de 4 mm. y uno solido de 5 mm cefálico al anterior. No se observa derrame pleural o neumotórax. En el tejido celular subcutáneo de la pared torácica derecha, se observa una opacidad mal delimitada con densidad de tejidos blandos, asociada a engrosamiento del plano dérmico, de 47 x 27 mm de diámetro. En la región del dorso izquierdo se observa un nódulo con densidad de partes blandas de 9 mm y otra área de engrosamiento cutáneo de 28 mm. Corazón y cámaras cardiacas de tamaño normal. Aorta, vena cava superior y troncos supraaórticos permeables, de calibre normal, con placas ateromatosas parcialmente calcificadas que no causan estenosis significativa. Tronco de la arteria pulmonar, ramas principales, segmentarias y subsegmentarias permeables. El tronco mide 17 mm de diámetro.

Impresión:
Adenopatías hiliares, mediastínicas y nódulos pulmonares bilaterales de aparición reciente, compatibles con implantes secundarios.